Hallazgos:
Árbol traqueo-bronquial principal permeable, con imágenes parietales nodulares traqueales que pueden corresponder a secreciones. No se observan focos de condensación. Aumento de tamaño de los múltiples nódulos pulmonares bilaterales y aparición de al menos dos nódulos, uno sólido de 6 mm en el segmento lateral del lóbulo medio (imagen 61) y otro en vidrio esmerilado de 5 mm en el segmento superior del lóbulo inferior izquierdo (imagen 62). La lesión sólida de mayor tamaño ubicada en el lóbulo inferior izquierdo, presenta aumento de su tamaño, medía 37 x 29 mm y actualmente mide 44 x 36 mm. Superficies pleurales y pericárdicas sin alteraciones. Corazón de tamaño normal. Grandes vasos mediastínicos de calibre y trayecto normales. Adenopatías subcarinales de hasta 22 mm, de similar tamaño que en examen previo. Persisten sin cambios las adenopatías hiliares izquierdas. Han aumentado de tamaño los linfonodos hiliares derechos hasta 13 mm. No se observa lesiones óseas destructivas.

Impresión:
Aumento de tamaño y cuantía de los nódulos pulmonares bilaterales. Adenopatías mediastínicas e hiliares, en el hilio derecho de mayor tamaño.